TC de tórax
Hallazgos: Examen técnicamente adecuado, con buena opacificación de la arteria pulmonar y de sus ramas. Defectos de llene hipodensos de aspecto crónico en rama lingular, en rama para el lóbulo medio, rama lobar inferior derecha y en ramas segmentarias y subsegmentarias de todos los lóbulos. Tronco de la arteria pulmonar aumentado de calibre, mide 37 mm de diámetro, con sus ramas principales también dilatadas. Ventrículo derecho de tamaño aumentado y con aumento de grosor de la pared lateral, alcanza en algunas regiones 10 mm. El resto de los grandes vasos mediastínicos de calibre y trayecto conservado. Arteria bronquial dilatada hasta 3,1 mm desde el arco aórtico distal. No se observa linfonodos mediastínicos aumentado de tamaño. No se observa derrame pleural ni pericárdico. Tráquea con escaso contenido mucoso. Discreto engrosamiento de las paredes bronquiales. Patrón en mosaico de perfusión pulmonar bilateral. No se observa focos de condensación ni nódulos sospechosos. Atelectasias subsegmentarias basales posteriores bilaterales. Nódulo calcificado en el tejido adiposo paracardíaco derecho de 17 mm. Esqueleto torácico sin lesiones traumáticas ni destructivas. Reflujo del medio de contraste hasta las venas suprahepáticas, sugerente de insuficiencia tricuspidea. Cálculo en vesícula, que mide 20 mm de diámetro.
Impresión diagnóstica: Hallazgos compatibles con tromboembolismo pulmonar crónico, asociado a hipertensión pulmonar. Colelitiasis.